TC de tórax
Hallazgos: Árbol traqueo-bronquial principal permeable. Tubo traqueal con extremo distal a 22 mm de la carina. Pulmones adecuadamente insuflados, sin imágenes de condensación ni nódulos. Atelectasias subsegmentarias en ambos lóbulos inferiores. Superficies pleurales y pericardio sin alteraciones. Corazón de tamaño normal. Grandes vasos mediastínicos de trayecto y calibre normales. No se observan linfonodos mediastínicos aumentados de tamaño. Esqueleto torácico sin lesiones. Escaso enfisema de las partes blandas supraclaviculares a derecha.
Impresión: Examen sin hallazgos patológicos.